Informe de TC de tórax
Descripción de hallazgos: Tráquea y bronquios principales permeables. No se observan focos de condensación ni nódulos pulmonares. No se identifica derrame pleural. Pericardio sin alteraciones. Corazón de tamaño normal. Calcificaciones en arterias coronarias. El tronco de la arteria pulmonar se observa permeable y presenta un calibre de 31 mm. Aorta permeable y de calibre conservado. No se observan linfonodos mediastínicos mayores a 10 mm. No se observan lesiones óseas traumáticas. Foco esclerótico en el 6to arco costal derecho, inespecífico, pudiera corresponder a foco de enostosis.
Impresión: Dilatación del tronco de la arteria pulmonar. Ateromatosis coronaria. Foco esclerótico costal derecho, inespecífico.